TC de tórax
Antecedentes: Colangiocarcinoma. No se cuenta con estudios previos para comparar.
Descripción de hallazgos: Árbol traqueobronquial principal permeable. No se identifican focos de condensación ni nódulos sospechosos. Linfonodos cisural derecho de 6 mm y subpleural del segmento lateral del lóbulo medio de 4 mm. No se identifica derrame pleural ni pericárdico. Corazón de tamaño normal. Grandes vasos mediastínicos sin alteraciones. No se identifican adenopatías mediastínicas ni hiliares. El estudio con ventana ósea no muestra lesiones. Dilatación de la vía biliar y esplenomegalia.
Impresión: Examen sin evidencias de diseminación en el tórax.